Tomografía computada de tórax

Hallazgos:
Examen técnicamente adecuado, con buena opacificación de la arteria pulmonar y sus ramas. Defecto de llene y leve dilatación compatibles con trombos de ramas segmentarias para los segmento posterior del LSD y basal lateral del LID. Tronco de la arteria pulmonar de 30 mm de diámetro. Cámaras cardiacas de tamaño conservado, con relación VD/VI < 1. Grandes vasos mediastínicos sin alteraciones. No se observan adenopatías mediastínicas. Superficies pleurales y pericardio sin alteraciones. Leve cantidad de líquido pericárdico. Árbol traqueo-bronquial principal permeable. Extensas áreas de opacidades en vidrio esmerilado bilaterales panlobares y focos de condensación, estos últimos de predominio en regiones posteriores de los lóbulos inferiores. Esqueleto torácico sin lesiones agresivas. Tubo traqueal en posición baja, se encuentra a 14 mm de la carina. Catéter venoso central yugular izquierdo con extremo distal en la aurícula derecha. Sonda enteral con extremo distal en cuerpo gástrico.

Impresión:
Tromboembolismo pulmonar de ramas segmentarias derechas de aspecto reciente, sin signos de sobrecarga del ventrículo derecho. Opacidades pulmonares bilaterales concordantes con neumonía por covid-19. Leve dilatación del tronco de la arteria pulmonar. Tubo traqueal en posición baja.